TOMOGRAFÍA COMPUTADA DE TÓRAX

HALLAZGOS:
Tráquea y bronquios permeables. Leve engrosamiento bronquial bilateral. No se observan focos de condensación. Opacidad nodular adyacente a la cisura menor, mayor derecha de 7 mm, de aspecto benigno. Dos nódulos subpleurales basales izquierdos de 5 mm. No se observa derrame o engrosamiento pleural. Aorta torácica de trayecto y calibre conservado. Aumento de calibre del tronco de la arteria pulmonar, mide 31 mm. Corazón de tamaño normal. Leve cantidad líquido pericárdico. No se observan adenopatías hiliares o mediastínicas. Linfonodos cervicales inferiores y axilares normales. Estructura ósea sin lesiones destructivas o infiltrativas.

IMPRESIÓN:
Pequeños nódulos pulmonares inespecíficos. Aumento de calibre del tronco de la arteria pulmonar que puede el contexto de hipertensión pulmonar. Leve derrame pericárdico.